Tomografía computada de tórax

Descripción de hallazgos:
Se logra opacificación suficiente de la arteria pulmonar, alcanzando 180 UH. Examen con artefacto en las bases por movimiento respiratorio. En estas condiciones no se observan defectos de llene en el árbol de la arteria pulmonar compatibles con trombos. Tronco de la arteria pulmonar de 27 mm de diámetro. Cámaras cardiacas de tamaño conservado, con relación VD/VI < 1. Grandes vasos mediastínicos sin alteraciones. Leve ateromatosis cálcica aórtica y de vasos supra aórticos. Placa blanda irregular en la aorta descendente. Puentes coronarios de arteria mamaria interna izquierda a DA y de AA a coronaria derecha, el segundo ocluido. No se observan linfonodos mediastínicos aumentados de tamaño. Superficies pleurales y pericardio sin alteraciones. Árbol traqueo-bronquial principal permeable. Pulmones adecuadamente insuflados, sin imágenes de condensación ni nódulos. Esqueleto torácico sin lesiones infiltrativas evidentes. Alambres de esternotomía bien ubicados.

Impresión:
Sin evidencias de tromboembolía pulmonar.